Informe de TC de tórax

Hallazgos:
Árbol tráqueo-bronquial principal permeable. Grandes vasos mediastínicos de trayecto y calibre normal. Enfisema pulmonar con bulas subpleurales apicales bilaterales. Y basal izquierda Pulmones bien insuflados, sin imágenes de condensación. Numerosos nódulos pulmonares bilaterales, los de mayor tamaño miden 6mm y se ubican en el lóbulo superior derecho y segmento superior del lóbulo inferior izquierdo. Cicatriz parenquimatosa del LSI. No se observa derrame pleural. No se observa linfonodos mediastínicos aumentados de tamaño. Corazón de tamaño normal. Imagen hipodensa de contornos irregulares en relación al lóbulo derecho de la tiroides.

Impresión:
Nódulos pulmonares billaterales, plantean granulomas versus implantes secundarios como principales diagnósticos diferenciales, eventualmente controlar con TAC en 3 meses. Nódulo tiroideo derecho que podría ser mejor caracterizado con ecografía.